Hallazgos:
Árbol tráqueo-bronquial principal permeable. Grandes vasos mediastínicos de trayecto y calibre normal. Pulmones bien insuflados, sin imágenes de condensación. Nódulo en el segmento apicoposterior del LSI, de 5 mm con densidad en vidrio esmerilado. En el segmento posterior del LSD se observa nódulo de 8 mm parcialmente calcificado. Se identifican otros nódulos pulmonares bilaterales menores 4 mm. No se observa derrame pleural. Linfonodos mediastinicos menores de 10 mm. Corazón de tamaño aumentado. Engrosamiento asimétrico del esófago de 5.4 cm de longitud por 24 de anteroposterior.y dilatación del segmento medio e inferior del esófago concordante con el diagnóstico de referencia.

Impresión:
Ca de esofago en etapificación. Nódulo en vidrio esmerilado en el LSI. Nódulos derechos menores de 4 mm de aspecto indeterminado. Se sugiere control.